Hallazgos:
Árbol traqueo-bronquial principal permeable. No se observa foco de condensación o vidrio esmerilado. No se observan nódulos mayores de 5 mm. Atelectasias subsegmentarias lingulares. No se observa derrame pleural ni pericárdico. Corazón de tamaño normal. Grandes vasos mediastínicos de calibre conservado. Mínima ateromatosis aortica. Pequeña hernia hiatal. No se observan linfonodos mediastinicos mayores de 10 mm. Esqueleto torácico sin lesiones destructivas. Aglunos cambios degenerativos dorsales.

Impresión:
Mínima ateromatosis aortica. Pequeña hernia hiatal.